Informe de TC de tórax

Hallazgos:
Árbol traqueo-bronquial principal permeable. Algunas secreciones traqueales y bronquios principales. Leve engrosamiento difuso de las paredes bronquiales. Dos nódulos pulmonares sólidos en LID, en contacto con la cisura mayor de 4 y 8 mm (imagen 186 y 190), con aspecto linfonodos intrapulmonares. Nódulo en vidrio esmerilado en LSI de 5 mm (imagen 161). Nódulo sólido de 5mm en LII segmento basal anterolateral (imagen 276). Pequeño nódulo de 4 mm en el segmento posterior de lóbulo superior derecho (imagen 101). Superficies pleurales y pericardio sin alteraciones. Corazón de tamaño normal. Grandes vasos mediastínicos de trayecto y calibre normales. Placa ateromatosa calcificada aislada del tronco arterial braquicefálico distal. No se observa linfonodos mediastínicos aumentados de tamaño. Esqueleto torácico sin lesiones destructivas. Primer arco costal derecho hipoplásico.

Impresión:
Pequeños nódulos pulmonares bilaterales, de naturaleza indeterminada.